Tomografía computada de tórax
Descripción de hallazgos: Tráquea y bronquios principales permeables. No se observa imágenes de condensación. Disminución de volumen y densidades lineales irregulares en lóbulo medio y lóbulo superior derecho, asociados a fenómenos de retracción del parénquima adyacente. Leves cambios actínicos en la periferia del lóbulo superior izquierdo. Enfisema pulmonar centrolobulillar bilateral mayor en los lóbulos superiores. Foco de opacidad en vidrio esmerilado en la periferia del segmento basal lateral del lóbulo inferior izquierdo, inespecífico. Pequeños nódulos pulmonares bilaterales menores de 4 mm. No se observa derrame pleural ni neumotórax. Grandes vasos mediastínicos permeables, con placas de ateroma parcialmente calcificadas parietales aórticas. Corazón de tamaño normal. Calcificaciones en arterias coronarias. Linfonodos mediastínicos de tamaño normal. Tiroides difusamente aumentada de tamaño, con múltiples nódulos heterogéneos, con áreas hipodensas y calcificaciones, uno de ellos de hasta 40 mm que se extiende hasta el mediastino anterosuperior. Reacción perióstica en la 4 costilla derecha.
Impresión diagnóstica: Cambios cicatriciales en el lóbulo superior derecho y lóbulo medio. Pequeños nódulos pulmonares bilaterales de naturaleza indeterminada. Enfisema pulmonar. Bocio multinodular endotorácico. Ateromatosis cálcica aórtica y de arterias coronarias.